Informe de TC de tórax

Hallazgos:
Árbol traqueo-bronquial principal permeable. Han aparecido numerosas pequeñas opacidades nodulares centrolobulillares, algunos de configuración en árbol en brote, que comprometen el lóbulo superior derecho, con leve de predominio del segmento anterior. También se observan escasos nódulos centrolobulillares en segmento basal posterior del lóbulo inferior derecho y en lóbulo medio. Escaso vidrio esmerilado asociado. Persiste la pequeña opacidad peribronquiolar del segmento superior de lóbulo inferior izquierdo, sin cambios (imagen 170). Trazas de enfisema pulmonar. Superficies pleurales sin alteraciones. Escaso líquido pericárdico, sin cambios. Corazón de tamaño normal. Grandes vasos mediastínicos de calibre y trayecto conservado. Ateromatosis parcialmente calcificada de la aorta y de vasos supra aórticos. La adenopatía paraaórtica de 7 mm (imagen 271) de menor tamaño que en estudio previo. No se han agregado adenopatías en mediastino. Leve incremento tamaño de linfonodos hiliares derechos, menores de 10 mm, probablemente reactivos. Esqueleto torácico sin lesiones óseas traumáticas ni destructivas evidentes. Espondilosis dorsal multisegmentaria. Reservorio de quimioterapia en región pectoral derecho con extremo distal del catéter. Nódulos tiroideos hipodensos sin variaciones. Reservorio de quimioterapia en región pectoral derecha, con extremo distal del catéter en aurícula derecha. Resto sin cambios.

Impresión diagnóstica:
Signos de bronquiolitis infecciosa en evolución de predominio en el lóbulo superior derecho. Diminución de tamaño de la adenopatía paraaórtica derecha.